Hallazgos: Arbol traqueobronquial con tubo endotraqueal en su lumen cuyo extremo distal se encuentra a 45 mm de la carina. Condensación del lóbulo inferior derecho y del segmento basal posterior del lóbulo inferior izquierdo. Nódulo calcificado en el segmento ápico-posterior del lóbulo superior izquierdo de 9 mm de diámetro asociado a opacidades lineales engrosadas de aspecto fibrótico. No se observa derrame pleural. Aorta ascendente y descendente de 40 y 33 mm de diámetro respectivamente ambas en límite superior de la normalidad. Diámetro del tronco de la arteria pulmonar de 33 mm. Cardiomegalia. Pericardio sin alteraciones. No se observan linfonodos mediastínicos mayores a 10 mm de diámetro en su eje menor.
Impresión diagnóstica: Condensación del lóbulo inferior derecho y el segmento basal posterior del lóbulo inferior izquierdo, que en el contexto de la paciente pueden tener origen infeccioso. Cardiomegalia. Aumento de calibre del tronco de la arteria pulmonar.